Descripción de hallazgos:
Árbol tráqueo-bronquial principal permeable. Persisten las múltiples opacidades irregulares y nódulos pulmonares, algunos de los cuales han aumentado su tamaño llegando a medir hasta 14 mm en el segmento ápicoposterior del lóbulo superior izquierdo, presentan contornos menos definidos y algunas un halo en vidrio esmerilado. Derrame pleural bilateral de moderada cuantía, mayor a izquierda, que ha aumentado respecto a control previo. Atelectasia pasiva casi total de lóbulos inferiores. No se observa linfonodos mediastínicos aumentados de tamaño. Corazón de tamaño normal. Grandes vasos mediastínicos de trayecto normal. Catéter venoso central yugular interno izquierdo con extremo en vena cava superior. Tronco de la arteria pulmonar de calibre normal, permeable en segmentos proximales. Las imágenes de abdomen superior muestran sobredistension de la vesicula.

Impresión diagnóstica:
Leve aumento de tamaño de opacidades pulmonares nodulares, algunas con halo en vidrio esmerilado. Derrame pleural bilateral en aumento. Atelectasia en lóbulos inferiores. Sobredistension de la vesicula, se sugiere valorar dirigidamente.